Hallazgos: Arbol tráqueo bronquial principal se observa permeable. Aorta y arterias pulmonares de trayecto y calibre normales. No se observa linfonodos mediastínicos aumentados de tamaño. Cámaras cardíacas de tamaño normal. No se observa nódulos pulmonares. Fina densidad lineal de aspecto cicatricial en el segmento superior del lóbulo inferior derecho, con algunas bronquiectasias por tracción adyacentes. Pequeña formación quística con contenido aéreo de 11 mm. de diámetro en el segmento basal posterior del lóbulo inferior izquierdo sin significado patológico de importancia.
Impresión: Sin evidencias de diseminación intratorácica de su enfermedad de base.